Tomografía computada de tórax
Hallazgos: Árbol traqueo-bronquial principal permeable. Persisten los signos de una enfermedad pulmonar intersticial caracterizado por áreas de retículo pulmonar intralobulillar subpleural sin gradiente apico basal, asociado a bronquiectasias y bronquiloectasias por tracción. Al comparar con estudios previos se ha agregado extenso compromiso parcheado en vidrio esmerilado del parénquima pulmonar, de predominio a izquierda, con patrón de empedrado en algunas zonas. Cambios postquirúrgicos con material de sutura en el aspecto posterior de los lobulos superior e inferior derechos. Derrame pleural derecho, leve. Granulomas calcificados apicales derechos. Corazón de tamaño normal. La aorta ascendente mide 30 mm y el tronco de la arteria pulmonar 32 mm. Algunos linfonodos mediastínicos han aumentado de tamaño al comparar con el estudio previo. El mayor de ellos subcarinal derecho mide 17 mm. Enfisema subcutáneo del hemitórax derecho leve a moderado.
Impresión: Enfermedad pulmonar intersticial difusa con elementos de fibrosis. Aparición de extenso vidrio esmerilado de predominio a izquierda, sospechoso de un compromiso infeccioso. Adenopatías mediastínicas, con mayor probabilidad reactivas. Dilatación del tronco de la arteria pulmonar, que puede estar en contexto de hipertensión pulmonar. Cambios quirúrgicos derechos. Leve enfisema subcutáneo derecho.